Hallazgos: Arteria pulmonar adecuadamente contrastada, de calibre normal, en dos ramas subsegmentarias del segmento posterior del lóbulo superior derecho se observan defectos de llene compatibles con tromboembolismo pulmonar. Corazón de tamaño normal, con relación VD-VI menor de 1. Aorta de calibre normal. No se observan adenopatías mediastínicas. Leve derrame pleural bilateral, mayor a izquierda, asociado a atelectásicas subsegmentarias bibasales. Leve enfisema centroacinar. No se observan focos de condensación ni masas pulmonares. Tráquea y bronquios principales permeables. En los cortes abdominales se observa moderada ascitis.
Impresión: Tromboembolismo pulmonar subsegmentario en segmento posterior de lóbulo superior derecho. Leve derrame pleural y atelectasia subsegmentarias bibasales. Leve enfisema. Ascitis.